Hallazgos:
Árbol traqueo bronquial principal permeable. Parénquima pulmonar sin imágenes de condensación. Pequeños nódulos 3 mm ubicados en lóbulo medio y en el segmento basal lateral del lóbulo inferior izquierdo, de aspecto indeterminado. No se observan linfonodos mediastínicos aumentados de tamaño. Corazón de tamaño normal. Pericardio sin alteración. Grandes vasos mediastínicos son de trayecto y calibre normales. No se observa derrame pleural. Esqueleto torácico sin evidencia de lesión destructiva.

Impresión diagnóstica:
Pequeños nódulos pulmonares de aspecto indeterminado.